Informe de TC de tórax

Hallazgos:
Árbol tráqueo-bronquial principal permeable. Como variante anatómica existe arteria subclavia derecha aberrante. Se ha reducido significativamente de tamaño la masa superior del hemitórax izquierdo, actualmente mide 1.9 x 4.7 en sus ejes axiales máximos y 4.4 cm cefalocaudal. La arteria pulmonar izquierda ha recuperado parcialmente su calibre, mide 6mm en su zona más estenótica y en este control es visible la rama lobar superior. Ha disminuido también la extensión al mediastino. Dos pequeñas opacidades nodulares derechas menores de 5 mm. No se observa derrame pleural. Linfonodos mediastínicos de tamaño normal. Corazón de tamaño normal.

Impresión:
Reducción significativa de tamaño de la masa del hemitórax izquierdo Pequeñas opacidades nodulares derechas